Hallazgos: Árbol tráqueo-bronquial principal permeable. No se observa imágenes de condensación. Pequeño nódulo poligonal de 4 mm en segmento superior del lóbulo inferior derecho (imagen 177, serie1) con el aspecto de linfonodo intrapulmonar, sin cambios. No se observa otros nódulos mayores de 4 mm. Superficies pleurales y pericardio sin alteraciones. No se observa derrame. Corazón de tamaño normal. Grandes vasos mediastínicos de calibre y trayecto conservado. Ateromatosis coronaria y aórtica. Catéter de reservorio en tejido celular subcutáneo supraclavicular derecho, con extremo distal insinuado en aurícula derecha. No se observa linfonodos mediastínicos, supraclaviculares ni axilares aumentados de tamaño. No se observa lesiones óseas destructivas en esqueleto torácico. Nódulo tiroideo derecho parcialmente calcificado, sin cambios.
Impresión: Control de Ca de colon, sin signos de diseminación intratorácica y sin cambios significativos respecto a estudio previo.